TC DE TÓRAX

HALLAZGOS:
Árbol traqueo-bronquial principal permeable. No se identifica imágenes de condensación. Nódulo en vidrio esmerilado en el segmento apical del lóbulo superior derecho de 8 mm (imagen 24) Nódulos subpleurales poligonales de 7 mm en el segmento lateral del lóbulo medio (imagen 207), de 3 mm en el segmento basal lateral del LII y otro de 6 mm en el segmento basal lateral del lóbulo inferior derecho (imagen 220), similares a TC de abdomen del 2013. Superficies pleurales y pericardio sin alteraciones. Corazón de tamaño normal. Grandes vasos mediastínicos de trayecto habituales. Ateromatosis parcialmente calcificada aórtica, con placas hipodensas de superficie irregular en la aorta descendente. Saliente de perfil sacular inferolateral izquierda en el arco aórtico, de unos 10 mm de profundidad. No se identifica linfonodos mediastínicos aumentados de tamaño. Fracturas vertebrales dorsales inferiores T9 y T11, con acuñamiento anterior y preservación del muro posterior vertebral. Hallazgos: Nódulo pulmonar en vidrio esmerilado del lóbulo superior derecho, indeterminado. Se sugiere controlar en 6-12 meses. Ateromatosis aortica. Aneurisma sacular del arco aórtico. Fracturas vertebrales dorsales bajas.